Descripción de hallazgos: Tráquea y bronquios principales permeables. Excisión de los nódulos antes descritos en LSD y LID. Cambios posquirúrgicos con imágenes de sutura a este nivel. Leve derrame pleural derecho con densidad en rango líquido, sin signos de tabicación. El nódulo del segmento basal del lóbulo inferior izquierdo ha aumentado de tamaño, medía 5 mm y mide 9 mm en este control (imagen 226). También ha aumentado levemente de tamaño un nódulo del lóbulo superior derecho adyacente a la cisura menor. Ha aparecido un nódulo en el lóbulo inferior derecho de 3 mm (imagen 209) y otro de 2 mm en este mismo lóbulo (imagen 171). Corazón y grandes vasos sin cambios. No se observa linfonodos mediastínicos aumentados de tamaño. No se identifican lesiones óseas traumáticas ni destructivas. Reservorio de quimioterapia con extremo distal en vena cava superior. Leve enfisema pared torácica derecha.
Impresión: Nódulos pulmonares derechos operados Leve derrame pleural derecho postquirúrgico. Aumento de tamaño de nódulos pulmonares y aparición de otros pequeños nódulos.